TC DE TÓRAX
HALLAZGOS: Árbol traqueo-bronquial principal permeable. No se identifican focos de condensación ni nódulos de carácter sospechoso. No se identifica derrame pleural ni neumotórax. Corazón de tamaño normal, pericardio sin alteraciones. Calcificaciones en arterias coronarias. Grandes vasos mediastínicos de trayecto y calibre normales. Escasas calcificaciones parietales en la aorta descendente. No se observan linfonodos mediastínicos ni hiliares aumentados de tamaño. Cambios degenerativos en la columna dorsal. No se identifica lesiones óseas traumáticas ni destructivas.
IMPRESIÓN: Ateromatosis aortocoronaria.